Descripción de hallazgos: Vía aérea principal permeable. No se observa focos de condensación ni nódulos pulmonares mayores de 4 mm. Atelectasias subsegmentarias en lóbulos superiores, lóbulo medio y bibasales. No se observa derrame pleural. Grandes vasos del mediastino permeables y de calibre conservado. Corazón de tamaño normal. Linfonodos mediastínicos normales. Esqueleto torácico sin lesiones destructivas.
Impresión diagnóstica: Examen sin hallazgos significativos.